HALLAZGOS: Árbol traqueo-bronquial principal permeable. No se observa imágenes de condensación. Pequeño nódulo en vidrio esmerilado ubicado en el segmento posterior de lóbulo superior derecho de 5 mm (Imagen 138), sin variación respecto a examen previo. Opacidad ovalada paracisural de 7 mm en segmento superior de lóbulo inferior derecho (imagen 173), con características de linfonodo intrapulmonar, sin cambios. Otra imagen paracisural izquierda de 4 mm, (imagen 132) con caracteristicas de linfonodo calcificado. No se observa otros nódulos mayores a 4 mm. Superficies pleurales y pericárdicas sin alteraciones. Corazón de tamaño normal. Grandes vasos mediastínicos de calibre y trayecto normales. No se observa linfonodos mediastínicos aumentados de tamaño. No se observa lesiones óseas traumáticas ni infiltrativas evidentes. Reservorio de quimioterapia en región supraclavicular derecha con extremo distal en vena cava superior. Lóbulo tiroideo derecho aumentado de tamaño hacia posterior, con imágenes hipodensas en su espesor.
IMPRESIÓN: Pequeño nódulo en vidrio esmerilado en el LSD, estable. Resto de examen sin cambios significativos.